Informe de TC de tórax
Antecedentes: Sinusitis aguda.
Hallazgos: Tráquea y bronquios de calibre normal, permeables. Engrosamiento difuso de las paredes bronquiales. Nódulos calcificados pulmonares derechos, benignos. Opacidad pulmonar focal subpleural de 12 mm en segmento basal posterior del lóbulo inferior derecho. No se identifican focos condensantes. No hay evidencias de derrame pleural. Corazón de tamaño normal. Arteria pulmonar de calibre conservado. Linfonodos calcificado en hilio pulmonar derecho y mediastínicos. No se observa adenopatías. No se identifica lesiones óseas destructivas.
Impresión: Opacidad pulmonar focal basal derecha, de naturaleza indeterminada. Se sugiere controlar.